TC de tórax

Hallazgos:
Leve artefacto por movimiento. Se logra adecuado contraste a nivel de tronco arteria pulmonar. No se observan defectos de llenado en la arteria pulmonar y sus principales ramas segmentarias sugerentes de trombosis. Tronco de arteria pulmonar de calibre conservado, mide 27 mm. No se observa signos de sobrecarga de ventrículo derecho, adecuada relación VD/VI, sin desviación septal. No se observa derrame pericárdico. Grandes vasos mediastínicos de trayecto y calibre normales. Leve ateromatosis parcialmente cálcica de arco aórtico. Vía aérea principal permeable. Atelectasias parciales de ambas bases pulmonares y en segmento lingular inferior. No se observan nódulos pulmonares. No se observa derrame pleural. No se observa linfonodos mediastínicos aumentados de tamaño. No se observa alteraciones en el esqueleto óseo.

Impresión:
Examen sin evidencias de tromboembolismo pulmonar. Atelectasias bibasales y de segmento lingular inferior. Leve ateromatosis aórtica.